Antecedentes:
Microangiopatía trombótica. Tratamiento con ciclofosfamida. Enfermedad nodular pulmonar.

Descripción de hallazgos:
En el territorio vascular pulmonar no se observan defectos de llene que sugieran trombos. El tronco de la arteria pulmonar levemente aumentada de calibre, mide 31 mm. Corazón con signos de sobrecarga derecha. Aorta torácica trayecto y calibre normal. Placas de ateroma en la pared aórtica y arterias coronarias. Dilatación de arterias segmentarias. Drenaje venoso anómalo del lóbulo superior izquierdo Leve cantidad de líquido pericárdico. Linfonodos hiliares y mediastínicos de tamaño normal. Vía aérea permeable. Han aumentado las opacidades pulmonares en vidrio esmerilado bilaterales, centrolobulillares, más confluentes en el lóbulo medio. Condensación en regiones posteriores de los lóbulos inferiores con broncograma aéreo. Leve derrame pleural bilateral. Estructura ósea sin lesiones.

Impresión:
Aumento de la opacidades nodulares centrolobulillares y condensación al comparar con estudio anterior. Considerar toxicidad a ciclofosfamida y hemorragia alveolar en el diagnóstico diferencial. Leve derrame pleural bilateral. Signos de hipertensión pulmonar. Drenaje venoso anómalo parcial del lóbulo superior izquierdo.